Tomografía computada de tórax

Hallazgos:
Vía aérea principal permeable. No se observan focos de condensación. Nódulos pulmonares sólidos de 4 y 5 mm en el segmento basal lateral del lóbulo inferior izquierdo (imágenes 171 y 178). Superficies pleurales y pericardio sin alteraciones. Corazón de tamaño normal. Grandes vasos mediastínicos de trayecto y calibre normales. Varias adenopatías axilares y retropectorales derechas, cervicales inferiores y prevasculares bilaterales y paratraqueal superior izquierda. Linfonodos de hasta 5 mm en la cadena mamaria interna derecha. Mama derecha aumentada de volumen a expensas de una masa heterogénea y de bordes irregulares, asociada a nódulo satélite y engrosamiento del plano cutáneo, contacta el músculo pectoral mayor, preservando un fino plano de clivaje adiposo. Esqueleto torácico sin lesiones.

Impresión:
Masa mamaria derecha neoplásica, concordante con antecedente, asociada a adenopatías axilares y retropectorales derechas, mediastínicas y cervicales inferiores bilaterales y en cadena mamaria interna derecha. Pequeños nódulos pulmonares izquierdos, inespecíficos.